Informe de TC de tórax

Descripción de hallazgos:
Árbol tráqueo-bronquial principal permeable. Grandes vasos mediastínicos de trayecto y calibre normal. Pulmones bien insuflados, sin imágenes de nódulos. Múlitples focos de condensación que comprometen el segmento apical y posterior del lóbulo superior derecho, segmentos superiores y basales de ambos lóbulos inferiores. No se observa derrame pleural. Se observan múltiples linfonodos mediastínicos de hasta 9 mm de diámetro menor, probablemente reactivos. Corazón de tamaño normal.

Impresión:
Neumonia multifocal.